HALLAZGOS:
Arbol traqueobronquial permeable. Estructuras vasculares mediastínicas sin alteraciones. No se observa linfonodos mediastínicos aumentados de tamaño. Numerosas lesiones quísticas pulmonares correspondientes a involución de metástasis. No presentan variaciones. No han aparecido nuevos nódulos pulmonares. Cámaras cardiacas de tamaño normal. No observa derrame pleural.